Tomografía computada de tórax

Hallazgos:
Tráquea y bronquios principales permeables. Focos múltiples de relleno alveolar parcheados comprometiendo segmento medial del lóbulo medio, los segmentos basales del lóbulo inferior izquierdo y escasos focos a nivel de la língula, no asociados a áreas de cavitación, bronquiectasias ni alteración intersticial del parénquima pulmonar. No observo derrame pleural. En el mediastino no se demuestra adenopatías. Las estructuras vasculares mediastínicas son de calibre normal. Esófago torácico sin alteraciones tomográficas. Se observa linfonodo hiliar izquierdo aumentado de tamaño hasta aproximadamente 10 mm de diámetro. Como hallazgo incidental hay un nódulo hipodenso en el lóbulo tiroideo izquierdo, de 7 mm. Pequeña lesión focal hepática del lóbulo derecho, de 1.8 mm de diámetro, hipodensa. Corazón de tamaño normal, no observo derrame pericárdico.

Impresión:
Múltiples focos de relleno alveolar bilaterales, compatibles con focos neumónicos. Adenopatía hiliar izquierda en este mismo contexto. Pequeño nódulo tiroideo, caracterizar con ultrasonido. Pequeña lesión focal hepática.